TOMOGRAFÍA COMPUTADA DE TÓRAX
HALLAZGOS: Aorta torácica de calibre y trayecto conservados en todos sus segmentos, con placas ateromatosas calcificadas en aorta y sus ramas. Medidas de la aorta: Segmento Medida (mm) Anillo valvular aórtico 19 Porción sinusal 32 Unión sino-tubular 27 Aorta ascendente 28 Aorta descendente 24 Aorta infradiafragmática 22 Aorta a la altura del tronco celíaco 20 Aorta infrarrenal 17 Tronco de la arteria pulmonar de 25 mm de diámetro. Corazón aumentado de tamaño. Linfonodos mediastínicos de tamaño normal. No se observa derrame pleural ni pericárdico. Árbol traqueo-bronquial principal permeable. Leve engrosamiento de la pared bronquial, de distribución difusa. Pequeño foco de condensación en la periferia del lóbulo superior izquierdo, otro foco de similares características en la periferia del lóbulo inferior izquierdo. No se observan nódulos sospechosos mayores de 3 mm mínimo enfisema pulmonar de predominio centrolobulillar, más evidente los segmentos superiores. Atelectasia de lóbulo medio. Esqueleto torácico con cambios degenerativos multisegmentarios. Disminución de altura del aspecto anterior de los cuerpos vertebrales del segmento dorsal medio, determinando hipercifosis.
IMPRESIÓN DIAGNÓSTICA: Angio-TC de aorta sin evidencias de disección. Cardiomegalia global. Leve engrosamiento parietal bronquial, difuso. Pequeños focos de condensación periféricos en el campo pulmonar izquierdo. Mínimo enfisema pulmonar de predominio centrolobulillar.